Hallazgos:
Árbol traqueobronquial permeable. Y Dilataciones bronquiales cilíndricas basales y patrón reticular basal bilateral sin variaciones significativas. No se observa imagen de condensación ni nódulos sospechosos. Superficies pleurales y pericardio sin alteraciones. Corazón tamaño normal. Grandes vasos mediastínicos de calibre trayecto normales. No se observan linfonodos mediastínicos ni hiliares aumentadas de tamaño. No se identifican lesiones óseas traumáticas ni destructivas. Pequeña hernia hiatal por deslizamiento y hernia de Bochdalek derecha, sin cambios. Nódulo tiroideo izquierdo, sin cambios.

Impresión:
Examen sin evidencia de lesiones secundarias. Dilataciones bronquiales y compromiso intersticial basal sin variaciones significativas.